TOMOGRAFÍA COMPUTADA DE TÓRAX

DESCRIPCIÓN DE HALLAZGOS:
Vía aérea principal permeable, con algunas secreciones en el lumen de la traquea. Enfisema pulmonar paraseptal y centrolobulillar bilateral mayor en los lóbulos superiores. Han aparecido extensas opacidades pulmonares en vidrio esmerilado de predominio peribroncovascular, mayores en los lóbulos superiores, con áreas nodulares de relleno alveolar bilaterales con broncograma aéreo, especialmente en el lóbulo superior derecho y un foco de condensación de densidad heterogénea que compromete el segmento apical del lóbulo superior derecho. No se observa derrame pleural ni neumotórax. La masa sólida del mediastino con extensión a la región paratraqueal hiliar derecha previamente descrita ha disminuido levemente de tamaño y actualmente contiene imágenes nodulares espontáneamente hiperdensas, por calcificaciones. No es posible evaluar la extensión del compromiso vascular en este estudio no contrastado. Aorta torácica y tronco de la arteria pulmonar de calibre conservado. Corazón de tamaño normal. Leve derrame pericárdico. Adenopatías supraclaviculares bilaterales, paratraqueales superiores, prevasculares, subaórticas y paracardíacas sin variaciones significativas. Pequeña hernia diafragmática posterior derecha con contenido adiposo. Reservorio pared torácica anterior derecha con catéter con extremo insinuado en aurícula derecha. Calcificaciones en las arterias coronarias. Fracturas costales bilaterales y alteración difusa del esqueleto torácico, con lesiones líticas y áreas escleróticas, no evidentes en estudio previo.

IMPRESIÓN:
Focos de condensación, relleno alveolar nodulares bilaterales y vidrio esmerilado, que pudieran ser de naturaleza infecciosa (que incluye infección por hongos) o corresponder a áreas de neumonia organizada. Masa mediastínica e hiliar derecha con leve menor tamaño que en estudio previo. Adenopatías supraclaviculares y mediastínicas bilaterales sin cambios significativos. Ateromatosis cálcica de arterias coronarias. Leve derrame pericárdico.